Tomografía computada de tórax

Hallazgos:
Examen técnicamente adecuado. La arteria pulmonar y sus ramas lobares y segmentarias se encuentran permeables, mide hasta 23 mm. en su eje transverso, no se observan imágenes intraluminales sugerentes de trombos. Aorta de trayecto y calibre normales, calcificaciones parietales de aorta torácica y coronarias. Relación ventrículo derecho ventrículo izquierdo es menor a 1. Las cámaras cardíacas son de características habituales. Se observan algunos linfonodos mediastínicos paratraqueales. Tráquea y bronquios principales permeables. Engrosamiento difuso de paredes bronquiales y discreta distorsión de lumenes segmentarios. No se observa condensaciones parenquimatosos ni nódulos. Atelectasia lineal del segmento superior del lóbulo inferior izquierdo. Se identifican al menos tres lesiones hepáticas, hipodensas, la mayor de ellas de 9 mm. En polo superior del riñón izquierdo se identifica lesión redondeada hipodensa de 5 UH que mide 26 mm.

Impresión:
Examen negativo para TEP. Lesiones focales hepáticas hipodensas, que pudieran corresponder a quistes, lo que sugiere estudiar en forma dirigida con ecografía abdominal. Lesión de aspecto quístico renal izquierdo, que se sugiere estudiar en forma dirigida con ecografía de abdomen. Pequeña atelectasia lineal del segmento superior del lóbulo inferior izquierdo.